Tomografía computada de tórax
Descripción de hallazgos: Vía aérea principal permeable. Persisten escasas dilataciones bronquiolares en lóbulos inferiores y lóbulo superior derecho. No se observan focos condensación. Engrosamientos pleurales focales con retículo asociado y algunas bronquiolectasias con signos de disminución de volumen en los segmentos apical y anterior del LSD y en el segmento medial del LM, sugerentes de cambios post actínicos, sin variaciones significativas.. Nódulo pulmonar de 3 mm descrito en el segmento lateral del LM (imagen 146), sin variaciones. No se observa nuevos nódulos pulmonares. Mínimo enfisema paraseptal en ambos lóbulos superiores, sin cambios. No se observa derrame pleural. Corazón de tamaño normal. Grandes vasos mediastínicos de calibre y trayecto normales. Placas de ateroma calcificadas en la aorta descendente. No se observa linfonodos mediastínicos mayores a 10 mm. Implante mamario a derecha. Esqueleto torácico sin lesiones de aspecto infiltrativo ni agresivo. Discreta discontinuidad de la cortical externa del quinto arco costal anterior derecho sin cambios.
Impresión: Pequeño nódulo pulmonar en LM estable. Resto de estudio sin variaciones significativas.